Hallazgos: Árbol traqueo-bronquial principal permeable. Engrosamiento bronquial. Pulmones hiperinsuflados, con enfisema severo de predominio panacinar , marcadamente heterogéneo con mayor compromiso de los lóbulos inferiores, donde confluye en bulas de hasta 69 mm. Determina atelectasia pasiva compresiva parcial de los lóbulos superiores. No se observan imágenes de condensación ni nódulos sospechosos. Superficies pleurales y pericardio sin alteraciones. Corazón de tamaño normal. Tronco de la arteria pulmonar de 32 mm. Asociado a dilatación de las ramas intrapulmonares de lóbulos superiores. Resto grandes vasos mediastínicos de trayecto y calibre normales. Ateromatosis aórtica. Adenopatía de 10 mm. en linea media anterior a traquea distal. Esqueleto torácico sin lesiones traumáticas ni infiltrativas evidentes. En imágenes de abdomen superior se observa colelitiasis.
Impresión diagnóstica: Extenso enfisema pulmonar panacinar cuyas características sugieren déficit de alfa 1 antitripsina. Adenopatía mediastínica inespecífica. Signos de hipertensión pulmonar. Ateromatosis aórtica. Colelitiasis.